HALLAZGOS: Tráquea y bronquios permeables, de calibre conservado. Parénquima pulmonar sin focos de condensación. Pequeño nódulo de 3 mm del LSD (imagen 42) y otro nódulo de 2 mm en este mismo lóbulo y en la cisura mayor en el lado izquierdo. Opacidades lineales periféricas en el LSI que sugieren cambios post actínicos. Escasas opacidades de lineales basales bilaterales y dilatación bronquial medial en el LID. No se observa derrame pleural. Grandes vasos del mediastino de trayecto y calibre conservado. Aterosclerosis aórtica. Corazón de tamaño normal. No se observan adenopatías hiliares o mediastínicas. No se observan adenopatías supraclaviculares, axilares. Nódulos tiroideos derechos calcificados. No se observan lesiones óseas. Gruesas calcificaciones en la mama izquierda. No se observan nódulos.
IMPRESIÓN DIAGNÓSTICA: Pequeños nódulos pulmonares derecho de naturaleza indeterminada, con mayor probabilidad un hallazgo benigno. Cambios actínicos periféricos en el LSI. Leves cambios fibrosos basales.